Tomografía computada de tórax

Descripción de hallazgos:
Árbol tráqueo bronquial principal permeable. No se observan focos de condensación. Se observan algunas bandas atelectásicas basales derecha. Nódulo de 2 mm subpleural en segmento apical superior del lóbulo inferior derecho. Nódulo de 3 mm en segmento basal medial del lóbulo inferior derecho. Nódulo de 3 mm en segmento basal antero medial del lóbulo inferior izquierdo. Se observa una adenopatía calcificada en el hilio pulmonar derecho de 15 mm de diámetro menor y algunos linfonodos mediastínicos calcificados. Corazón de tamaño conservado. Grandes vasos mediastínicos permeables, de calibre conservado. Se observan calcificaciones parietales aórticas y corona radiada izquierda. Se observa un puente óseo entre los arcos costales posteriores de la sexta y séptimas costillas derechas.

Impresión:
Pequeños nódulos pulmonares bilaterales de aspecto indeterminado.